TC de tórax

Antecedentes clínicos:
Nódulos pulmonares. Cáncer de tiroides operado.

Hallazgos:
Adecuada insuflación pulmonar. No identifico focos de condensación. Pequeños nódulos pulmonares de 3mm en segmento anterior del lóbulo superior derecho (imagen 86 y 101), y otros de 5 mm y de morfología poligonal en segmentos basal lateral del lóbulo inferior derecho (imagen 188 y en el segmento basal lateral del lóbulo inferior izquierdo (imagen 214). Corazón de tamaño normal. Grandes vasos mediastínicos de calibre y trayecto conservados. Superficies pleurales y pericardio sin alteraciones. Linfonodos mediastínicos menores de 10 mm. No identifico lesiones agresivas en esqueleto torácico.

Impresión:
Pequeños nódulos pulmonares, indeterminados. Los de mayor tamaño si bien impresionan corresponder a linfonodos intrapulmonares por su morfología, se sugiere controlar dado antecedentes de seguimiento de neoplasia conocida.